Informe de TC de tórax
Hallazgos: Examen técnicamente adecuado, con buena opacificación de la arteria pulmonar y sus ramas principales. No se identifican defectos de llene en el árbol arterial sugerentes de tromboembolismo pulmonar. Pequeño foco de condensación y algunas opacidades en vidrio esmerilado peribroncovascular en la língula. Asocia algunas imágenes de tapones mucosos en bronquios subsegmentarios. Se observa además otros pequeños focos de opacidad en vidrio de la foco de vidrio esmerilado en segmento basal anterior del LID y basal anteromedial del LII. Leve engrosamiento bronquial bilateral. Superficies pleurales y pericardio sin alteraciones. Restantes grandes vasos mediastínicos sin alteraciones. Corazón de tamaño normal. No se identifican adenopatías mediastínicas ni axilares. Esqueleto torácico sin lesión de aspecto destructivo infiltrativo evidentes.
Impresión diagnóstica: Examen sin evidencias de tromboembolismo pulmonar. Discreto foco de condensación en língula inicial y áreas de vidrio esmerilado peribroncovasculares bilaterales de aspecto inflamatorio infeccioso.